Tomografía computada de tórax

Hallazgos:
Árbol traqueo-bronquial principal permeable. Retículo intra e interlobulillar asociado a bronquiectasias y bronquiolectasias por tracción, de distribución peribroncovascular y subpleural, sin gradiente ápico basal. Hacia los lóbulos superiores, se identifican áreas de atenuación en mosaico. No se observa panalización ni nódulos sospechosos. Superficies pleurales y pericardio sin alteraciones. Corazón aumentado de tamaño. Atromatosis aórtica y coronaria. Dilatación del tronco de la arteria pulmonar , mide 37 mm, y de sus ramas intraparenquimatosas. Aumento del número de linfonodos mediastínicos, paratraqueales, subcarinales, subaórticos, paraaórticos y prevasculares. Esqueleto torácico sin lesiones traumáticas ni infiltrativas evidentes. A nivel retroperitoneal, en situación prerrenal izquierda, se identifica una masa sólida, con densidad de partes blandas y algunas áreas de densidad grasa, con calcificaciones en su espesor, que podría corresponder a un teratoma.

Impresión:
Enfermedad pulmonar difusa fibrosante, con características no típicas de UIP. Considerar entre los diagnósticos diferenciales neumonía por hipersensibilidad. Masa retroperitoneal sugerente de teratoma. Se sugiere estudio dirigido.